Informe de TC de tórax
Descripción de hallazgos: Arbol tráqueo bronquial principal permeable. En parénquima pulmonar se demuestra un nódulo de 3 mm. en segmento ápico posterior de lóbulo superior izquierdo y uno de 4 mm. en segmento antero-medial del lóbulo inferior izquierdo, no han variado respecto a examen previo. No observo derrame pleural. Aorta y arteria pulmonar de calibre normal. No hay alteraciones pericárdicas. En mediastino no se demostró adenopatía. Corazón de tamaño normal. Vía venosa por vía subclavia izquierda con extremo distal en vena cava superior.
Impresión diagnóstica: Control de pequeños nódulos pulmonares, estables.